Descripción de hallazgos:
Árbol traqueo-bronquial principal permeable. Atelectasia parcial-cicatricial del segmento apical del LID. Atelectasias subsegmentarias en LM, língula y lóbulos inferiores. No se observa imágenes de condensación. Nódulos sólidos (3) de hasta 3 mm en el LSI (imágenes 51, 60 y 69). Nódulo sólido de 2 mm en el segmento basal posterior del LII (imagen 111). Superficies pleurales y pericardio sin alteraciones. Corazón de tamaño normal. Calcificaciones coronarias y en el plano valvular aórtico. Aorta y arteria pulmonar de calibre normal. Placas parietales aorticas calcificadas. Linfonodos mediastínicos e hiliares de tamaño normal, algunos linfonodos calcificados. Imágenes líticas de aspecto no agresivo en cuerpos vertebrales, posiblemente hemangiomas. Foco esclerótico de 6 mm en el 7° arco costal izquierdo, compatible con foco de enostosis. Nódulos tiroideos bilaterales.

Impresión diagnóstica:
Pequeños nódulos pulmonares bilaterales, de naturaleza indeterminada. Ateromatosis aorto-coronaria. Cicatriz parenquimatosa en el segmento superior del LID. Imágenes líticas en cuerpos vertebrales y esclerótica en costilla izquierda, de aspecto no agresivo.